TC de tórax
Hallazgos: Árbol traqueo-bronquial principal permeable. Cicatriz pleuroparenquimatosa apical izquierda, sin cambios. Nódulos sólidos de hasta 7 mm en língula (Imagen 205) y en lóbulo inferior izquierdo (Imágenes 184, 187, 229, 239, 247, 253); sin variaciones significativas. No se han agregado nuevas opacidades pulmonares ni nódulos mayores de 3 mm. No se observa derrame pleural. Atelectasias subsegmentarias basales izquierdas. Corazón de tamaño normal. Pericardio sin alteraciones. Grandes vasos mediastínicos de trayecto y calibre normales. Linfonodos mediastínicos calcificados, sin cambios. Adenopatía hiliar derecha de 12 mm, de discreto mayor tamaño en comparación con estudio previo. Esqueleto torácico sin lesiones infiltrativas.
Impresión diagnóstica: Nódulos pulmonares estables, sin nuevos nódulos. Adenopatía hiliar derecha, de discreto mayor tamaño.